Hallazgos: Examen con falta de opacificación de las ramas subsegmentarias distales. No se observan defectos de llene compatibles con trombo. Tronco de la arteria pulmonar de 30 mm de diámetro. Aumento de tamaño en VD, con relación VD/VI > 1. Grandes vasos mediastínicos sin alteraciones. Ateromatosis calcificada en arco aórtico. Persiste similar tamaño la adenopatía paraaórtica. Superficies pleurales y pericardio sin alteraciones. Árbol traqueo-bronquial principal permeable. Enfisema pulmonar centrolobulillar confluente y paraseptal sustancial, sin cambios. Disminución de los focos de vidrio esmerilado en lóbulos superiores y medio. Similar tamaño y densidad de los focos de condensación de los lóbulos inferiores. Se han agregado pequeños focos de condensación periféricos en lóbulos superiores el lóbulo medio, pero hay disminución del tamaño de los de los lóbulos inferiores. Ha aparecido derrame pleural bilateral moderado, con densidad líquida en el que determina atelectasia pasiva de los segmentos basales de lóbulos inferiores. Esqueleto torácico sin lesiones. Se ha instalado un tubo de traqueostomía, con extremo distal a 44 mm de la carina. Sonda enteral con extremo distal infradiafragmático.
Impresión: Dilatación del tronco arteria pulmonar. Diminución de tamaño de los focos en vidrio esmerilado en lóbulos superiores y medio. Foco de condensación en lóbulos inferiores sin cambios significativos. Derrame pleural bilateral moderado. Resto estudio sin cambios significativos.